TC de tórax
Hallazgos: Árbol traqueo-bronquial principal permeable. No se observa focos de condensación. Dos nódulos de 3 mm en el segmento apical del lóbulo superior derecho (imágenes 23 y 49, serie 3). Nódulo de 2 mm en el segmento apicoposterior de lóbulo superior izquierdo (imagen 65). Superficies pleurales y pericardio sin alteraciones. Corazón de tamaño normal. Grandes vasos mediastínicos del trayecto y calibre normales. No se observa linfonodos mediastínicos aumentados de tamaño. Esqueleto torácico sin lesiones traumáticas ni destructivas.
Impresión: Pequeños nódulos pulmonares bilaterales de naturaleza indeterminada.